Hallazgos: Vía aérea central permeable. Engrosamiento de las paredes bronquiales. Engrosamiento septal liso asociado a vidrio esmerilado de predominio central bilateral y difuso sin cambios. Persisten los focos parcheados y pequeñas condensaciones periféricas, de predominio a derecha, algunas de ellas de menor densidad. Persisten atelectasias parciales de lóbulos inferiores. Leve enfisema paraseptal y centroacinar sin cambios. Nódulo sólido de 7 mm en segmento anterior del LSD (imagen 165), sin cambios. Leve derrame pleural bilateral, de densidad líquida y sin signos de loculación, que ha aumentado a izquierda y disminuido a derecha. Cardiomegalia con dilatación biauricular de predominio izquierdo. Moderado derrame pericárdicon de mayor cuantía. Calcificaciones coronarias. Tronco de la arteria pulmonar mide 30 mm, sin cambios. Restantes grandes vasos mediastínicos de trayecto y calibre normal. Placas de ateroma calcificadas aórticas y supraaórticas. Catéter epicutáneo derecho con extremo distal en unión cavoatrial. Adenopatías mediastínicas, axilares y cervicales bajas izquierdas de similar tamaño. Resto sin cambios significativos.
Impresión: Persisten los focos de vidrio esmerilado, así como los signos de congestión linfática y el derrame pleural bilateral leve. Dada la persistencia de estos hallazgos sin variaciones significativas, se deben considerar secundarios a proceso linfoproliferativo conocido. Moderado derrame pericárdico, de mayor cuantía. Resto sin cambios significativos que consignar.